Hallazgos:
Árbol traqueo-bronquial principal permeable. Bronquiectasias cilíndricas en los lóbulos inferiores y la língula. No se observa focos de condensación. Los nódulos que se controlan se han mantenido en su mayoría estables y algunos han disminuido de tamaño; por ejemplo, el nódulo del LID que previamente medía 7 mm permanece sin cambios significativos (Imagen 199), el nódulo del lóbulo superior izquierdo persiste de 15 mm (Imagen 176), un nódulo del segmento anterior del lóbulo superior derecho ha disminuido de 7 a 5 mm (imagen 158) y los nódulos del LII que medían 12 y 5 mm en este control miden 10 y 5 mm (Imagen 255). No han aparecido nuevos nódulos pulmonares. Bandas atelectásicas en ambas bases. No se observa derrame pleural. Corazón de tamaño normal. Pericardio sin alteraciones. Grandes vasos mediastínicos de trayecto y calibre normales. No se identifica linfonodos mediastínicos ni hiliares mayores a 10 mm. Cambios degenerativos de la columna dorsal, sin evidencia de lesiones destructivas. Reservorio de quimioterapia en región pectoral derecha, con extremo distal en vena cava superior.

Impresión:
Estabilidad de la mayoría de los nódulos en control y leve disminución de tamaño de algunos de ellos. No han aparecido nuevos nódulos pulmonares. Bronquiectasias bibasales.